TC de tórax
Descripción de hallazgos: Tráquea y bronquios fuentes permeables. Extenso derrame pleural izquierdo, con densidad de agua, sin signos de loculación, determina atelectasia casi completa del pulmón izquierdo, eversión de la cúpula frénica izquierda y desplazamiento del mediastino hacia la derecha. Tejido con densidad partes blandas que compromete la superficie extrapleural posterior e inferior izquierda, que se extiende al mediastino posterior y a la pared torácica, con un espesor máximo de 27 mm. Algunas imágenes densas en el espesor del derrame en el receso posterior izquierdo, pudieran ser de origen hemático. Grandes vasos mediastínicos permeables. Placas de ateroma calcificadas parietales aórticas y en troncos supraaórticos. Corazón de tamaño normal, no se observa derrame pericárdico. Calcificaciones coronarias y el plano valvular aórtico. Adenopatías mediastínicas paratraqueales superiores izquierdas, paratraqueales inferiores derechas, prevertebrales y retrocrurales de hasta 14 mm. Adenopatías axilares derechas de hasta 26 mm. No se observa condensaciones en el pulmón derecho. Marcapasos pectoral izquierdo, con extremos de electrodos en orejuela derecha y tercio apical del VD. Alambres de esternotomía continuos. Clips de revascularización miocárdica. No se observa lesiones óseas de carácter agresivo. Lesión hepática hipodensa de aspecto quístico en el segmento IV A. Adenopatías retroperitoneales de hasta 31 mm.
Impresión: Extenso derrame pleural izquierdo. Tejido con densidad partes blandas extrapleural izquierdo y mediastínico, posiblemente en contexto de enfermedad de base. Adenopatías mediastínicas, axilares derechas y retroperitoneales. Ateromatosis aortocoronaria.